Tomografía computada de tórax

Antecedentes clínicos: Sd. consuntivo + anemia severa. Obs Ca de mama, estudio de primario/diseminación. Hallazgos Examen con importantes artefactos de movimiento, lo que disminuye la sensibilidad examen. Árbol traqueo-bronquial principal permeable. Engrosamiento intersticial septal bilateral, en el lóbulo superior derecho y en el segmento apical del lóbulo superior izquierdo. Numerosos nódulos periféricos centrolobulillares y subpleurales de hasta 11 mm, ubicados en el lóbulo superior derecho, segmento lateral de lóbulo medio y segmentos laterales y posteriores del lóbulo inferior derecho. Bandas atelectásicas subsegmentarias en las bases de ambos campos pulmonares No se identifica derrame pleural ni pericárdico. Cardiomegalia con aumento de tamaño de ambas aurículas. Tronco la arteria pulmonar de calibre aumentado, de 35 mm. Ateromatosis calcificada en el arco aórtico. El resto de grandes vasos mediastínicos de trayecto y calibre normales. Nódulo de densidad quística bien delimitado, que mide 18 mm, ubicado en el espacio mediastínico. prevascular. No se identifican adenopatías mediastínicas. No se observan lesiones óseas destructivas en el esqueleto torácico. Nódulo de 11 mm en el espesor del tejido mamario derecho, de bordes irregulares y con mayor captación de medio de contraste en su parénquima adyacente.

Impresión diagnóstica:
Engrosamiento del intersticio septal en ambos lóbulos superiores, que podría corresponder a signos edema intersticial. El diagnóstico diferencial es con linfangitis carcinomatosis. Nódulos en el campo pulmonar derecho, sugerentes de etiología inflamatoria- infecciosa. Controlar. Lesión de aspecto quístico simple en el espacio mediastínico prevascular. Cardiomegalia con aumento tamaño de ambas aurículas. Dilatación del tronco arteria pulmonar, compatible con algunos signos de hipertensión pulmonar. Ateromatosis calcificada aórtica. Nódulo en la mama derecha, no caracterizable adecuadamente en este estudio.